Tomografía computada de tórax
Hallazgos: Vía aérea central permeable. Pulmones sin imágenes sugerentes de contusión pulmonar. No se observan nódulos de aspecto sospechoso. Nódulo pericisural de 3 mm en el segmento apicoposterior de lóbulo superior izquierdo, con aspecto de linfonodo intrapulmonar. No se aprecia derrame pleural ni neumotórax. Corazón de tamaño normal. Pericardio fino, sin derrame. Numerosas calcificaciones coronarias difusas que comprometen la DA, primera diagonal y coronaria derecha. Grandes vasos mediastínicos de calibre y trayecto normales. No se observan linfonodos mediastínicos aumentados de tamaño. Aumento de la densidad en mediastino prevascular, con aspecto de tejido tímico. No se identifican lesiones traumáticas agudas en el esqueleto torácico. Algunos cuerpos óseos adyacentes a apófisis espinosas de las vértebras dorsales, de aspecto no reciente y cambios degenerativos de la columna dorsal.
Impresión: Examen sin evidencias de lesión traumática aguda en el tórax. Ateromatosis coronaria, mayor a lo esperable para la edad.